TOMOGRAFÍA COMPUTADA DE TÓRAX
HALLAZGOS: Árbol traqueo-bronquial principal permeable. No se observa focos de condensación. Pequeño nódulo de 3 mm en el plano cisural menor (imagen 123), sin cambios respecto a estudio previo. Superficies pleurales y pericardio sin alteraciones. Ascenso del hemidiafragma izquierdo. Corazón de tamaño normal. Grandes vasos mediastínicos de calibre y trayecto conservado. No se observa adenopatías mediastínicas. Esqueleto torácico sin lesiones traumáticas ni infiltrativas evidentes. Espondilosis y osteocondrosis de columna dorsal. Reservorio de quimioterapia retropectoral derecho con extremo distal en vena cava superior. Aumento de densidad en el plano cutáneo pectoral superior izquierdo y leve cantidad líquido supraclavicular.
IMPRESIÓN DIAGNÓSTICA: Pequeño nódulo pulmonar derecho, sin cambios. Cambios inflamatorios de la región pectoral y supraclavicular izquierda.